Hallazgos:
Árbol tráqueo bronquial principal permeable, con algunas secreciones endotraqueal. Enfisema pulmonar centrolobulillar de predominio en las regiones medias y superiores. No se observan imágenes de condensación. Se observan dos nódulos sólidos de 6 y 7 mm, ubicados en el segmento lateral del lóbulo medio y en el segmento basal lateral del lóbulo inferior izquierdo, sin cambios respecto a examen previo. Pequeño nódulo calcificado de 5 mm basal derecho. No se observan linfonodos mediastínicos aumentados de tamaño. Corazón de tamaño normal. Pericardio sin alteraciones. Grandes vasos mediastínicos son de trayecto y calibre normal. No se observa derrame pleural. Esqueleto torácico sin lesiones destructivas.

Impresión:
Nódulos pulmonares sin cambios respecto a examen previo. Enfisema pulmonar.